TC DE TÓRAX
DESCRIPCIÓN DE HALLAZGOS: Examen técnicamente adecuado, con buena opacificación de la arteria pulmonar y sus ramas. No se observan defectos de llene en el árbol arterial pulmonar compatibles con trombos. Tronco de la arteria pulmonar de 19 mm de diámetro. Cámaras cardiacas de tamaño conservado, con relación VD/VI < 1. Disminución de calibre de la vena subclavia izquierda, con distribución de medio de contraste a través de colaterales. Resto de los grandes vasos mediastínicos sin alteraciones. No se observan linfonodos mediastínicos aumentados de tamaño. Vía aérea central permeable. Pulmones adecuadamente insuflados, sin imágenes de condensación ni nódulos sospechosos. Superficies pleurales y pericardio sin alteraciones. Esqueleto torácico sin lesiones destructivas. Incidentalmente se observa una lesión densa hepática de 15 mm, indeterminada.
IMPRESIÓN: Examen sin evidencias de tromboembolismo pulmonar ni imágenes de condensación. Signos de estenosis de la vena sublcavia izquierda ¿opérculo torácico?. Se sugiere evaluar en diferido.